Hallazgos: Árbol tráqueo bronquial principal permeable. Enfisema centrolobulillar de predominio en los lóbulos superiores y enfisema paraseptal en ambos ápices, particularmente a derecha. Nódulo de 4 mm de diámetro en el lóbulo medio (imagen 116). Nódulo sólido parcialmente calcificado subpleural de 4 mm en el segmento posterior del lóbulo superior derecho (imagen 47). Nódulo de 4 mm en el segmento medial del lóbulo medio (imagen 142). Nódulos calcificados bilaterales, benignos. No se observa imágenes de condensación. Superficies pleurales y pericardio sin alteraciones. Corazón de tamaño normal. Grandes vasos mediastínicos de calibre y trayecto normales. Algunas placas de ateroma parcialmente calcificadas aórticas. No se observa linfonodos mediastínicos de tamaño aumentado. Esqueleto torácico sin lesiones destructivas evidentes.
Impresión diagnóstica: Enfisema pulmonar. Pequeños nódulos pulmonares, de naturaleza indeterminada.